Hallazgos:
Examen técnicamente adecuado, con buena opacificación de la arteria pulmonar y sus ramas. No se observa defectos de llene en el árbol arterial pulmonar compatibles con trombos. Tronco de la arteria pulmonar de 28 mm de diámetro. Cámaras cardiacas de tamaño conservado, con relación VD/VI < 1. Calcificaciones del plano valvular aórtico anillo mitral y de arterias coronarias. Leve derrame pericárdico. Ateromatosis parcialmente calcificada de la aorta y vasos supraaórticos. Leve dilatación aorta ascendente, mide 42 mm. Marcapasos en región pectoral izquierda con extremo de electrodos en orejuela y ventrículo derechos. Adenopatías paratraqueales inferiores, subcarinales e hiliares de hasta 12 mm. Derrame pleural bilateral, de leve-moderada cuantía, mayor a derecha, asociado a atelectasia parcial de los lóbulos inferiores y de la língula. Árbol traqueo-bronquial principal permeable. Focos parcheados de opacidades en vidrio esmerilado peribroncovasculares en lóbulos superiores, con algunas condensaciones a derecha, asociados a engrosamiento septal liso bilateral, también mayor en lóbulos superiores y del intersticio axial. Bandas parenquimatosas subpleurales en segmento posterior del LSD. Leve acuñamiento anterior del cuerpo vertebral L1.

Impresión:
Examen sin evidencias de tromboembolismo pulmonar. Hallazgos tomográficos inespecíficos para neumonía por COVID-19. Signos de edema pulmonar. Derrame pleural bilateral leve a moderado. Adenopatías mediastínicas e hiliares. Leve derrame pericárdico. Dilatación de aorta ascendente. Ateromatosis aortocoronaria y de vasos supraaórticos.